TC de tórax
Antecedentes clínicos de estenosis en colon sigmoides. Obs Ca de colon. Hallazgos. Tráquea y bronquios de calibre normal, permeables. Atelectásicas subsegmentarias en ambas bases pulmonares. No se identifican lesiones nodulares pulmonares. No se observa derrame pleural. Corazón de tamaño normal. Escaso líquido pericárdico, fisiológico. Arteria pulmonar de calibre conservado. Aorta de calibre y trayecto normales, con placas de ateroma calcificadas. Tronco vasculares supraaórticos de calibres normales. No se identifican adenopatías en mediastino. No se observan lesiones óseas.
Impresión diagnóstica: Examen sin evidencias de diseminación al tórax. Ateromatosis aórtica.